TC DE TÓRAX
DESCRIPCIÓN DE HALLAZGOS: Árbol traqueo-bronquial principal permeable. No se observan imágenes de condensación. Nódulos sólidos de 3 mm en segmento superior del LII (imagen 174), de 4 y 3 mm en segmento basal lateral (imágenes 229 y 237) y de 2 mm en el segmento lingular (imagen 181), sin cambios significativos de tamaño. Algunos nódulos adosados a las cisuras, con el aspecto de linfonodos intrapulmonares, sin cambios. No han aparecido nódulos pulmonares sospechosos. Superficies pleural y pericárdica sin alteraciones. Corazón de tamaño normal. Grandes vasos mediastínicos de calibre y trayecto normales. No se observa linfonodos mediastínicos ni hiliares aumentados de tamaño. Esqueleto torácico sin lesiones infiltrativas evidentes.
IMPRESIÓN: Nódulos pulmonares estables en tamaño y número.